Tomografía computada de tórax
Hallazgos: No se observan defectos de llene en el árbol arterial pulmonar compatibles con trombos. Tronco de la arteria pulmonar de 29 mm de diámetro. Cámaras cardiacas de tamaño conservado. Grandes vasos mediastínicos sin alteraciones. Adenopatías subaórticas, hiliares y lobares bilaterales, sin cambios con respecto a estudio previo. Engrosamiento nodular pleural y pericárdico bilateral, mayor a izquierda. Derrame pleural izquierdo, de mayor cuantía que en el estudio previo, actualmente severo. Tráquea y bronquios principales permeables, con mucosidad en la pared posterior traqueal media. Atelectasia casi completa del lóbulo inferior izquierdo y de los segmentos lingular superior y apicoposterior del lóbulo superior izquierdo. Atelectasia parcial de los segmentos lingular inferior y anterior del lóbulo superior izquierdo. Múltiples nódulos pulmonares sólidos bilaterales, el mayor en el lóbulo inferior derecho, sin cambios. Esqueleto torácico sin lesiones traumáticas ni infiltrativas evidentes. Resto del examen sin cambios significativos.
Impresión diagnóstica: Examen sin evidencias de tromboembolismo pulmonar. Severo derrame pleural izquierdo, de mayor cuantía respecto a examen previo. Atelectasia casi completa del lóbulo inferior izquierdo y de los segmentos lingular superior y apicoposterior del lóbulo superior izquierdo y atelectasia parcial de los segmentos lingular inferior y anterior del lóbulo superior izquierdo, más acentuado que en examen previo. Resto del examen sin cambios significativos.